Informe de TC de tórax
Descripción de hallazgos: Estudio limitado por abundantes artefactos de movimiento, en estas condiciones: Aorta torácica de calibre y trayecto conservados en todos sus segmentos. Calcificaciones parietales en aorta y troncos supra-aórticos. No se identifican dilataciones aneurismáticas ni flap de disección. Tronco de la arteria pulmonar de 29 mm de diámetro. Se identifican tenues defectos de llene parcial de ramas segmentarias basales izquierdas hacia distal que impresionan corresponder a artefactos de flujo. Corazón aumentado de tamaño. Extensa arteromatosis cálcica de arterias coronarias y calcificación valvular aórtica. Superficies pleurales y pericardio sin alteraciones. Linfonodos mediastínicos de tamaño normal. Árbol traqueo-bronquial principal permeable. No se identifican imágenes de condensación. Atelectasias subsegmentarias bi-basales. Dos nódulos pulmonares sólidos en el segmento superior del LII de 4 mm. Fracturas por aplastamiento de cuerpos vertebrales de T8 y T9. Además se oberva depresión de la plataforma superior de L2. No se identifican otras lesiones traumáticas ni infiltrativas del esqueleto torácico. Quistes renales bilaterales de aspecto simple.
Impresión: Estudio sin evidencias de disección ni aneurismas de la aorta torácica. Ateromatosis aorto-coronaria. Cardiomegalia. Nódulos pulmonares de naturaleza indeterminada. Fracturas por aplastamiento de T8 y T9.